Descripción de hallazgos:
Árbol traqueobronquial principal permeable. Tubo pleural bien posicionado. Parénquima pulmonar presenta moderado enfisema de distribución preferente centrolobulillar y predominio en lóbulos superiores. Algunas imágenes de impactación mucosa bronquial. Bronquiectasias cilíndricas en el segmento superior del lóbulo inferior derecho. No observo imagen de consolidación. Opacidad hipo ventilatoria basal posterior bilateral. En el mediastino no observo adenopatías, leve aumento de tamaño de linfonodos hiliares derechos, inespecífica. Sonda enteral por esófago torácico con extremo distal dirigido hacia abdomen. Vías venosas una periférica y otra yugular a derecha, ambas con extremo en vena cava superior. Ateromatosis de la aorta torácica con placas de superficie irregular en segmento descendente.

Impresión diagnóstica:
Bronquiectasias del lóbulo inferior derecho, algunas imágenes de impactación mucosa asociada. Moderado enfisema. Ateromatosis de la aorta torácica.